INFORME DE TC DE TÓRAX
HALLAZGOS: Vía aérea principal permeable. Nódulo adosado de 3 mm en el segmento superior del lóbulo inferior izquierdo (imagen 151), con características de linfonodo típico. No se observa focos de condensación. Superficies pleurales y pericardio sin alteraciones. Corazón de tamaño normal. Grandes vasos mediastínicos de trayecto y calibre normales. No se observan linfonodos mediastínicos aumentados de tamaño. Ausencia de las apófisis espinosas de T7 y T8, en contexto postquirúrgico. Esqueleto torácico sin lesiones infiltrativas. Reservorio de quimioterapia infraclavicular derecho, con extremo distal de catéter en vena cava superior.
IMPRESIÓN: Sin evidencia de diseminación torácica de primario conocido.